Tomografía computada de tórax

Descripción de hallazgos:
No se observan defectos de llene en el árbol arterial pulmonar compatibles con trombos. Tronco de la arteria pulmonar de 29 mm de diámetro. Corazón levemente aumentado de tamaño. Cámaras cardiacas con relación VD/VI < 1. Grandes vasos mediastínicos sin alteraciones. No se observan linfonodos mediastínicos aumentados de tamaño. Superficies pleurales y pericardio sin alteraciones. Leve derrame pleural izquierdo. Tráquea permeable. Se observa obstrucción del bronquio interlobar derecho por contenido con densidad de partes blandas. Atelectasias del lóbulo inferior derecho y segmentarias basales izquierdas. Fracturas en los aspectos laterales de los arcos costales 5° a 9° izquierdos. Fractura conminuta de rasgo principal oblicuo del cuerpo de la escápula izquierda y de la espina de la escápula, sin compromiso de la articulación gleno-humeral. Se observa un cuerpo extraño de densidad metálica adyacente al hígado.

Impresión:
Tronco de la arteria pulmonar de diámetro dentro del límite alto de la normalidad. Obstrucción del bronquio interlobar derecho por contenido con densidad de partes blandas que determina atelectasia del lóbulo inferior derecho. Atelectasias segmentarias basales izquierdas. Leve derrame pleural izquierdo. Fractura conminuta de la escapula izquierda, sin compromiso de la articulación gleno-humeral. Fracturas de los arcos costales 5° a 9° izquierdos.